Informe de TC de tórax

Hallazgos:
Nódulos pulmonares sin cambios al comparar con estudio anterior. El mayor de ellos se ubica en el lóbulo inferior derecho adyacente a la superficie pleural, mide 6 mm. Pequeñas imágenes cálcicas inferiores bilaterales sin cambios. Grandes vasos del mediastino y corazón sin cambios. Linfonodos hiliares y mediastínicos de tamaño normal. No se observan lesiones óseas destructivas. Pequeño nódulo tiroideo derecho hipodenso, de 8 mm. Reservorio con catéter con extremo en vena cava superior.

Impresión:
Nódulos pulmonares estables al comparar con estudio anterior.